TC de tórax

Hallazgos:
Tráquea y bronquios principales permeables. Aorta y arteria pulmonar de calibre normal. Corazón de tamaño normal. Adenopatía epipericárdica de 14 mm.. No se observan otras adenopatías hiliares ni mediastínicas. Moderado derrame pleural derecho asociado a leve neumotórax con atelectasia pasiva del lóbulo inferior derecho. Banda atelectasica y pequeño foco de condensación pulmonar basal en el lobulo inferior izquierdo. No se observan lesiones en el parénquima pulmonar.

Impresión:
Hidroneumotórax derecho con atelectasia del lóbulo inferior ipsilateral.